Hallazgos: Examen limitado por artefactos de movimientos. Árbol traqueo-bronquial principal permeable. Engrosamiento bronquial bilateral difuso. Pequeños traqueocele y bronquiceles de los bronquios principales, con contenido aéreo. Pulmones hipoinsuflados, con engrosamiento intersticial periférico de predominio bibasal y áreas parcheadas de opacidades en vidrio esmerilado que tienden a confluir. Superficies pleurales y pericardio sin alteraciones. Cardiomegalia. Grandes vasos mediastínicos de trayecto normal. Tronco de la arteria pulmonar mide 31 mm de calibre. Ateromatosis aórtica. Marcapasos DAI en el subcutáneo del hemitórax superior izquierdo con electrodos con extremo distales situados en la aurícula derecha, VD y seno coronario. Aparente conglomerado adenopático paratraqueal derecho de hasta 57 mm y adenopatias hiliares. Esqueleto torácico sin lesiones traumáticas ni infiltrativas evidentes. Clips quirúrgicos en mediastino. Alambres de esternotomía continuos, sin fractura. Incidentalmente se aprecia colelitiasis.
Impresión: Enfermedad pulmonar intersticial difusa, con fibrosis de predominio bibasal. Las áreas parcheadas de opacidades en vidrio esmerilado bilaterales impresionan estar en contexto inflamatorio-infeccioso como primera posibilidad diagnóstica. Parece menos probable una etiología congestiva. Adenopatìas hiliares y paratraqueales, que puede tener origen inflamatorio. Signos de hipertensión pulmonar y cardiomegalia.